TOMOGRAFÍA COMPUTADA DE TÓRAX

DESCRIPCIÓN DE HALLAZGOS:
Árbol traqueo bronquial principal permeable. Cambios postquirúrgicos en relación a segmentectomía basal lateral del LII. Opacidades de relleno alveolar con algunas burbujas aéreas y opacidad en vidrio esmerilado en casi la totalidad del lóbulo inferior izquierdo, con atelectasia parcial de éste y del segmento inferior de la língula, asociado a leve derrame pleural izquierdo con densidad en rango líquido. Finas bandas atelectásicas en el segmento basal posterior del lóbulo inferior derecho. Mínimo neumotórax apical izquierdo. No se observa derrame pericárdico. Corazón de tamaño normal. Grandes vasos mediastínicos de calibre y trayecto normales. Linfonodos mediastínicos levemente aumentados de tamaño. Esqueleto torácico sin lesiones traumáticas ni infiltrativas evidentes. Enfisema de partes blandas de la pared torácica y cervical lateral izquierdo.

IMPRESIÓN DIAGNÓSTICA:
Condensación con componente atelectásico en el lóbulo inferior izquierdo y língula. Leve derrame pleural izquierdo. Enfisema de la pared torácica izquierda.